Tomografía computada de tórax
Descripción de hallazgos: Vía aérea principal permeable, secreciones abundantes traqueales y en bronquios principales. Engrosamiento parietal bronquial difuso. Divertículo traqueal derecho, sin signos de complicación. Ha aumentado el derrame pleural bilateral, especialmente a derecha, siendo moderado, con densidad de agua. No se observa neumotórax. Colección extrapleural anterior derecha, a nivel del lóbulo medio, ha disminuido de densidad, de similar tamaño, espesor máximo de 28 mm. Han aparecido algunas opacidades en vidrio esmerilado y en banda peribroncovasculares y periféricas en los lóbulos superiores, lóbulo medio y língula y un foco de condensación periférico en el segmento anterior del lóbulo superior izquierdo. Enfisema pulmonar paraseptal leve y centrolobulillar moderado. Grandes vasos mediastínicos permeables, dilatación de la arteria pulmonar de 32 mm. Calcificaciones parietales aórticas y en troncos supraaórticos. Corazón de tamaño normal. Calcificaciones coronarias extensas, signos de cirugía de revascularización coronaria y stent en arteria CD. Leve cantidad de líquido pericárdico y en el mediastino retroesternal, este último con bolsillo de mayor tamaño de 15 mm de espesor, no se observa neumomediastino ni colecciones delimitadas. Linfonodos hiliares y mediastínicos de hasta 10 mm. Catéter central periférico izquierdo con extremo distal en vena innominada, catéter yugular derecho con extremo distal en vena cava inferior. Alambres de esternotomía continuos. No se observan signos de osteólisis esternal, la distancia máxima entre los segmentos esternales es de 3 mm. Electrodos epicárdicos.
Impresión: Neumonía multifocal, con patrón indeterminado para covid 19. Aumento del derrame pleural bilateral, mayor a derecha. Colección hemática extrapleural derecha, de menor densidad. Leve derrame pericárdico y leve cantidad de líquido mediastínico anterior, en contexto postquirúrgico. Ateromatosis aortocoronaria, con cambios de revascularización miocárdica. Dilatación de la arteria pulmonar. Enfisema pulmonar.